TC DE TÓRAX
DESCRIPCIÓN DE HALLAZGOS: Examen técnicamente adecuado, con buena opacificación de la arteria pulmonar y sus ramas. No se observa defectos de llene en el árbol arterial pulmonar compatibles con trombos. Tronco de la arteria pulmonar de 31 mm de diámetro. Cámaras cardiacas de tamaño conservado, con relación VD/VI < 1. Calcificaciones en arterias coronarias. Aneurisma fusiforme a nivel del cayado de la aorta, inmediatamente a continuación del nacimiento de la arteria subclavia izquierda, el aneurisma presenta un diámetro máximo de 65 mm y una extensión de 80 mm. Restantes porciones de la aorta severamente elongada y tortuosa, con extensas placas ateromatosas mixtas. Ateromatosis cálcica de vasos supraaórticos. No se identifica linfonodos mediastínicos aumentados de tamaño. Superficies pleurales y pericardio sin alteraciones. Árbol traqueo-bronquial principal permeable. No hay imágenes de condensación ni nódulos sospechosas de mayores 6 mm. Bronquiectasias cilíndricas en el segmento apical y posterior del lóbulo superior derecho. Esqueleto torácico sin lesiones destructivas evidentes. Quistes hepáticos de aspecto simple de hasta 10 mm.
IMPRESIÓN: Examen sin evidencias de tromboembolismo pulmonar agudo. Aneurisma fusiforme a nivel del cayado de la aorta, distal al nacimiento de la arteria subclavia izquierda, según lo descrito. Extensa enfermedad ateromatosa aórtica, coronaria y de vasos supraaórticos. Bronquiectasias del lóbulo superior derecho.